Descripción de hallazgos:
Derrame pleural loculado basal izquierdo. Por lo menos 3 colecciones independientes, de forma lenticular y paredes engrosadas captantes, una posteromedial de 38 mm, otra en plano cisural de 20 mm., y la mayor, ubicada en seno costofrenico, mide 60 mm x 30 mm. El pulmón subyacente presenta atelectasia pasiva y ocupación mucosa bronquial. Árbol tráqueo-bronquial principal permeable. Grandes vasos mediastínicos de trayecto y calibre normal. Aorta ascendente de 25 mm de diámetro. Aorta descendente de 21 mm de diámetro. Tronco arteria pulmonar de 22 de diámetro. Banda lineal de aspecto cicatricial en segmento posterior del LID. Nódulo calcificado de 3 mm en el segmento lateral del LM (imagen 148). Linfonodos mediastínicos aumentados de tamaño, el mayor de los cuales es paratraqueal y mide 11 mm. Hernia hiatal. Corazón de tamaño normal. Extensa calcificación coronaria. Nódulo hipodenso con centro calcificado en hígado.

Impresión:
Empiema pleural izquierdo multiloculado, atelectasia pasiva del parénquima pulmonar subyacente.